Tomografía computada de tórax

Hallazgos:
Árbol tráqueo-bronquial principal permeable. Grandes vasos mediastínicos de trayecto y calibre normal. Pulmones bien insuflados, sin imágenes de condensación. Enfisema centrolobulillar de predominio apical. No se observa derrame pleural ni neumotórax. No se observa linfonodos mediastínicos aumentados de tamaño. Algunos linfonodos calcificados. Corazón de tamaño normal.

Impresión diagnóstica:
Enfisema centrolobulillar.